Hallazgos:
Árbol tráqueo-bronquial principal permeable. Grandes vasos mediastínicos de trayecto tortuoso y calibre conservado. Pulmones bien insuflados, sin imágenes de condensación ni nódulos. Bronquiectasias cilíndricas aisladas bibasales, algunas con impactación mucosa. Banda atelectásica basal lateral del lóbulo inferior derecho. No se observa linfonodos mediastínicos aumentados de tamaño. No se observa derrame pleural. Corazón de tamaño aumentado. Placas de ateroma calcificado en arco aórtico. Esqueleto óseo con cambios degenerativos multisegmentarios. Imagen calcificada de 5 mm en pared costal anterior derecha, con aspecto de granuloma calcificado. Quistes renales bilaterales de aspecto simple. Pequeños linfonodos de 4 mm retrocurales derechos.

Impresión:
No se observan signos de enfermedad pulmonar difusa. Atelectasia basal del LID. Quiste simples renales bilaterales.